TC de tórax

Descripción de hallazgos:
Tráquea y bronquios principales permeables. Pulmones insuflados de volumen y arquitectura normales. Opacidades en vidrio esmerilado centrolobulillares agrupadas en lóbulo inferior izquierdo. No observo derrame pleural ni pericárdico. No se demostró linfoadenopatías mediastínicas. Corazón y grandes vasos con de calibre y trayecto conservados. No hay lesiones óseas destructivas evidentes.

Impresión:
Las opacidades descritas en lóbulo inferior izquierdo son sugerentes de bronquiolitis celular, se sugiere controlar.